TOMOGRAFÍA COMPUTADA DE TÓRAX

HALLAZGOS:
Tráquea y bronquios principales de calibre normal y permeables. El nódulo pulmonar descrito previamente en el segmento basal medial del lóbulo inferior derecho mide 1,5 cm, sin cambios respecto al examen previo. No se observan otros nódulos pulmonares. Finas bandas atelectásicas lineales en ambas bases. Han aparecido en segmentos basal medial derecho y basal antero medial izquierdo, persisten en segmentos basales posteriores derechos. Linfonodos subcarinales que miden hasta 22 mm, sin aumento significativo de tamaño. No se observan otras adenopatías mediastínicas. Grandes vasos y corazón de tamaño normal.

IMPRESIÓN DIAGNÓSTICA:
Nódulo pulmonar y adenopatía subcarinal sin variaciones significativas respecto a examen de Noviembre de 2009.